Hallazgos: Árbol traqueo-bronquial principal permeable. Atelectasias subsegmentarias en lóbulo medio y língula inferior. No se identifican imágenes de condensación ni aparición de nódulos sospechosos. Superficies pleurales normales. Corazón de tamaño normal. Leve derrame pericárdico, que se distribuye en la región inferior. Grandes vasos mediastínicos de trayecto y calibre normales. No se observan linfonodos mediastínicos aumentados de tamaño. Esqueleto torácico sin lesiones traumáticas ni infiltrativas evidentes.
Impresión: Control de ampuloma operado, sin evidencias de diseminación torácica secundaria. Leve derrame pericárdico.